Informe de TC de tórax
ANTECEDENTES: Control masa LSI - lóbulo medio. Adenopatías mediastínicas, linfoma tratado. Se cuenta con estudio previo del 20/04/18 para comparar. ANTECEDENTES: Árbol traqueo-bronquial principal permeable. Con impactaciones mucosas. Engrosamiento bronquial y bronquiectasias cilíndricas en segmentos basales posteriores bilaterales y língula, asociado a algunas atelectasias lineales. En relación a los bronquios del segmento apicoposterior del lóbulo superior izquierdo se observan 2 opacidades de bordes irregulares y contornos espiculados, con aumento de tamaño considerable respecto a estudio previo, la que se encuentra más proximal en relación al bronquio mide 16 x 14 mm (imagen 90) y la más distal 30 x 13 mm. (imagen 111) No se observa estenosis ni obstrucción del bronquio adyacente. En relación al bronquio del segmento medial del lóbulo medio se observa masa de 30 x 14 mm de bordes espiculados (imagen 182), sin cambios respecto a estudio previo, que determinan atelectasias subsegmentarias hacia distal. Opacidad nodular peribronquial en lóbulo inferior izquierdo de 9 mm (imagen 233). Foco de relleno alveolar periférico en segmento lateral del lóbulo medio, de 20 mm (imagen 240). Estas opacidades no eran evidentes en el estudio previo. Superficies pleurales y pericardio sin alteraciones. Corazón de tamaño normal. Catéter de quimioterapia con extremo distal en vena cava superior. Placa calcificada en el origen de la arteria carótida común derecha. El resto los grandes vasos mediastínicos de calibre y trayecto conservado. No se observan adenopatías mediastínicas. Cambios degenerativos de columna dorsolumbar. No se observan lesiones óseas infiltrativas evidentes.
Impresión: Múltiples opacidades pulmonares nodulares de distribución preferente peribronquial, que respecto a tomografía previa disponible muestran un lento crecimiento y han aparecido nuevas, evolución sugerente de enfermedad neoplásica, el diagnóstico diferencial incluye neumonía en organización. Bronquiectasias y signos de bronquiolitis de predominio en lóbulos inferiores.